DESCRIPCIÓN DE HALLAZGOS:
Vía aérea traqueo bronquial principal permeable. No se observan imágenes de condensación. No se observan nódulos pulmonares. Superficies pleurales y pericárdicas sin alteraciones. Corazón de tamaño normal. Grandes vasos mediastínicos de calibre y trayecto normales. El tronco de la arteria pulmonar mide 26 mm, y la aorta ascendente mide 33 mm. No se observan linfonodos mediastínicos de más de 10 mm de diámetro menor. No se observan lesiones óseas destructivas. Catéter venosos derecho con su extremo distal a nivel vena cava derecha. Área esclerótica 4to arco costal derecho. Imagen esclerótica de cabeza humeral que impresiona lesión de estirpe condroide no destructiva.

IMPRESIÓN DIAGNÓSTICA:
Estudio sin evidencia de diseminación de patología de base.